Tomografía computada de tórax

Antecedentes clínicos:
Isquemia crítica extremidades inferiores, sospecha de disección aórtica, enfermedad renal crónica, diabetes.

Descripción de hallazgos:
Examen limitado por marcado artefacto de movimiento respiratorio y adquisición en espiración. Aorta torácica permeable, sin hematoma intramural ni flap de disección. Presenta extensas placas de ateroma parietales de predominio hipodenso, prácticamente todas de superficie ulcerada. Dilatación de la aorta descendente proximal y del arco distal hasta 42 mm. Troncos supraaórticos permeables en el origen, destacando una placa de predominio hipodenso de superficie irregular en la AC común derecha, a la altura de la glándula tiroides. Tronco de la arteria pulmonar de calibre conservado, sin trombos en sus ramas principales, estas últimas están algo dilatadas. Corazón con aumento de tamaño de las cámaras izquierdas. No se observa derrame pericárdico. Calcificaciones coronarias y del anillo mitral. No se observa adenopatías. Linfonodo prevascular izquierdo de 7 mm, inespecífico. Leve derrame pleural bilateral. Hernia hiatal por deslizamiento. Vía aérea principal permeable. Divertículo traqueal posterolateral derecho. No se observa focos de condensación. Opacidades en vidrio esmerilado bilaterales de distribución parcheada y predominio superior, asociadas a engrosamiento septal liso. No se observa lesiones óseas destructivas. Nódulo heterogéneo tiroideo derecho de aproximadamente 19 mm.

Impresión diagnóstica:
Extensa ateromatosis aórtica, con placas de aspecto vulnerable difusas, especialmente en arco y aorta descendente y, en menor medida, en AC común derecha. Dilatación del arco y aorta ascendente proximal. Leve derrame pleural bilateral. Signos de congestión pulmonar. Cardiomegalia. Ateromatosis coronaria. Hernia hiatal.